Tomografía computada de tórax

Hallazgos:
Tráquea y bronquios permeables, de calibre normal. En el paréquima pulmonar se observan extensas opacidades de relleno alveolar, gran parte de ellas de morfología nodular que predominan en el pulmón izquierdo y se asocian a aumento de densidad en vidrio esmerilado. En ambos pulmones se observan algunas zonas de engrosamiento septal, particularmente en los ápices pulmonares y en la base del hemitórax derecho. Derrame pleural izquierdo leve a moderado y derrame pleural marginal derecho. Grandes vasos de trayecto y calibre conservado. Placa de ateroma calcificada en la pared aórtica y en arterias coronarias. Corazón aumentado de tamaño. Gruesas calcificaciones en el anillo de la válvula mitral. Linfonodos mediastínicos e hiliares aumentados de tamaño, el mayor de ellos subcarinal de 29 mm. Linfonodos axilares aumentados de tamaño, de hasta 14 mm.

Impresión:
Extensas opacidades de relleno alveolar bilateral que pueden corresponder a neumonia. Plantea el diagnóstico diferencial con un compromiso neoplásico pulmonar. Adenopatías mediastínicas. Cardiomegalia. Ateroesclerosis aórtica y coronaria.